TC de tórax
Descripción de hallazgos: Árbol traqueo-bronquial principal permeable. Pulmones sin imágenes de condensación ni nódulos sospechosos. Pequeños granulomas calcificados. Superficies pleurales y pericardio sin alteraciones. Corazón de tamaño normal. Grandes vasos mediastínicos de trayecto y calibre normales. No se observan linfonodos mediastínicos aumentados de tamaño. Nódulo en relación al mismo y El lóbulo tiroideo izquierdo, de 22 mm. Esqueleto torácico sin lesiones. Espondilosis de segmentos dorsales altos.
Impresión diagnóstica: Nódulo tiroideo.